Tomografía computada de tórax

Descripción de hallazgos:
Traquea y bronquios principales permeables. En el parénquima pulmonar se advierte un nódulo no calcificado de 2 mm en el lóbulo inferior izquierdo. No observo áreas de condensación ni masas pulmonares. No observo derrame pleural. Grandes vasos mediastínicos de calibre y configuración habitual. Corazón de tamaño normal. Pericardio sin alteraciones. No observo adenopatías mediastínicas. No se demostró lesiones óseas.

Impresión:
Pequeño nódulo pulmonar de aspecto tomográfico indeterminado. Resto sin hallazgos de significado patológico.